TC DE TÓRAX
HALLAZGOS: Árbol tráqueo bronquial principal permeable. No se observa focos de condensación ni nódulos de carácter sospechoso. Superficies pleurales y pericardio sin alteraciones. Corazón de tamaño aumentado a expensas de la aurícula izquierda. Grandes vasos mediastínicos de calibre y trayecto normales. No se observa linfonodos mediastínicos de tamaño aumentado. Esqueleto óseo sin lesiones destructivas evidentes. Reservorio quimioterapia en región pectoral derecha, con extremo distal de catéter en vena cava superior.
IMPRESIÓN: Examen sin evidencias de compromiso secundario. Dilatación auricular izquierda.